Antecedentes: Hemoperitoneo, daño hepático crónico, hepatocarcinoma quimioembolizado en 2014.
Descripción de hallazgos: Examen limitado por artefacto de movimiento respiratorio y adquisición en espiración. Elevación del hemidiafragma derecho. Vía aérea principal permeable. No se observa focos de condensación. Atelectasia casi completa del lóbulo inferior izquierd y parcial del lóbulo inferior derecho y de la língula. Nódulos sólidos pulmonares bilaterales de distribución aleatoria, los de mayor tamaño a derecha en el segmento apical del lóbulo superior de 18 mm y a izquierda en el segmento anterior del lóbulo superior, de 17 mm. Leve derrame pleural derecho y moderado a izquierda. No se observa neumotórax. Grandes vasos del mediastino permeables. Calcificaciones parietales aórticas. Corazón de tamaño normal. No se observa derrame pericárdico. No se identifica adenopatías mediastínicas. Esqueleto torácico sin lesiones destructivas. Catéter yugular izquierdo con extremo distal en vena braquiocefálica derecha. Aumento de tamaño con nódulos de la glándula tiroides.
Impresión: Atelectasias bilaterales, con mayor compromiso del lóbulo inferior izquierdo. Derrame pleural leve a derecha y moderado a izquierda. Nódulos pulmonares bilaterales, que pueden corresponder a implantes secundarios. Ateromatosis aórtica. Bocio nodular.